TOMOGRAFÍA COMPUTADA DE TÓRAX
DESCRIPCIÓN DE HALLAZGOS: Tráquea y bronquios principales permeables. En el lóbulo inferior derecho se ve dos nódulos pulmonares, uno de 5 mm en el segmento basal posterior y de 4 mm en el segmento basal lateral, ambos de ubicación subpleural, no calcificados. No observo evidencia de enfermedad intersticial. En el tercio medio del esófago torácico hay un engrosamiento con densidad de partes blandas y escaso realce tras la administración de contraste que compromete principalmente la pared lateral derecha del esófago, contacta la aorta descendente y la rama derecha de la arteria pulmonar, sin signos de infiltración de estas estructuras, y se extiende aproximadamente por 6 cm en el eje céfalo-caudal. No observo adenopatías mediastínicas. Aorta y la arteria pulmonar de calibre normal, corazón de tamaño conservado. Pericardio fino y sin derrame.
IMPRESIÓN: Engrosamiento tumoral del esófago torácico que de acuerdo a antecedentes corresponde a una neoplasia primaria. No se observa evidencias tomográficas de infltración de estructura mediastínicas, ni adenopatías. Pequeños nódulos pulmonares de lóbulo inferior derecho, de aspecto indeterminado, pueden corresponder a linfonodos.